Tomografía computada de tórax
Hallazgos: Aorta torácica de calibre conservado, sin imágenes parietales espontáneamente hiperdensas ni flap de disección. Origen de los troncos supraaórticos, tronco celiaco, arteria mesentérica superior y arterias renales sin alteraciones. Tronco de la arteria pulmonar de calibre normal. No se observa imágenes sugerentes de trombos en la circulación pulmonar principal. Leve aumento de diámetro del ventrículo derecho. Linfonodos mediastínicos de tamaño normal. Linfonodo hiliar derecho de 5 mm. Vía aérea principal permeable. Imágenes nodulares bien definidas de 4 mm dependientes de la pared anterior de los bronquios segmentarios basal medial y basal anterior del lóbulo inferior derecho, que pudieran corresponder a secreciones endobronquiales. Opacidades nodulares en vidrio esmerilado centrolobulillares parcialmente confluentes en los segmentos basales del lóbulo inferior derecho y otras opacidades similares menos definidas peribroncovasculares en el segmento apical del lóbulo superior derecho. Algunos nódulos pulmonares bilaterales, el mayor de 4 mm en segmento anterior del lóbulo superior derecho. No se observa derrame pleural. Pequeña hernia hiatal por deslizamiento. Imágenes focales hipodensas renales bilaterales de aspecto quístico. Fracturas costales derechas de aspecto antiguo.
Impresión: Opacidades nodulares centrolobulillares en vidrio esmerilado pulmonares derechas, que pudieran ser de naturaleza inflamatoria - infecciosa. Nódulos pulmonares bilaterales de naturaleza indeterminada. Leve dilatación del ventrículo derecho. Pequeña hernia hiatal por deslizamiento.